Informe de TC de tórax

Descripción de hallazgos:
Examen técnicamente adecuado, con buena opacificación de la arteria pulmonar y sus ramas. No se observan defectos de llene en el árbol arterial pulmonar compatibles con trombos. Tronco de la arteria pulmonar de 37 mm de diámetro, con dilatación de ramas arteriales principales. Corazón aumentado tamaño en forma global, con relación VD/VI < 1. Calcificaciones parietales aórticas. Resto de grandes vasos mediastínicos sin alteraciones. No se observan linfonodos mediastínicos aumentados de tamaño. Placas pleurales calcificadas bilaterales. Pericardio sin alteraciones. Árbol traqueo-bronquial principal permeable. Opacidad en vidrio esmerilado en el segmento posterior del lóbulo superior derecho. Esqueleto torácico sin lesiones traumáticas recientes. Marcapasos bicameral con extremos distales en aurícula y ventrículo derechos.

Impresión:
Examen sin evidencias de tromboembolismo pulmonar. Opacidad en vidrio esmerilado pulmonar derecha, puede estar en contexto inflamatorio infeccioso. Dilatación del tronco de la arteria pulmonar con signos sugerentes de hipertensión pulmonar. Cardiomegalia. Ateromatosis aórtica. Placas pleurales calcificadas bilaterales.